INFORME DE TC DE TÓRAX

DESCRIPCIÓN DE HALLAZGOS:
Árbol traqueo-bronquial principal permeable. Parénquima pulmonar sin imágenes de condensación ni nódulos sospechosos. Corazón de tamaño normal. No se observa derrame pericárdico. Grandes vasos mediastínicos de trayecto y calibre normales No se observan linfonodos mediastínicos aumentados de tamaño. No se observa derrame pleural. Reservorio de quimioterapia en subcutáneo anterior al pectoral derecho, con extremo distal del catéter en vena cava superior. Esqueleto torácico sin lesiones óseas destructivas.

IMPRESIÓN:
Examen sin evidencias de diseminación intratoracica de primario conocido.